INFORME DE TC DE TÓRAX
DESCRIPCIÓN DE HALLAZGOS: Tráquea y bronquios principales permeables. Nódulo calcificado parcialmente en el segmento apical del lóbulo inferior izquierdo, de 3.7 mm de diámetro, sin variaciones significativas respecto a control previo. No se observa otros nódulos pulmonares. Mínimo enfisema de distribución centrolobulillar. No observo derrame pleural. En el mediastino no se observa adenopatías. Hay linfonodos densamente calcificados en el hilio pulmonar izquierdo, que no han variado significativamente. Arteria y arteria pulmonar de calibre normal, calcificaciones en el plano valvular, aórtico y las arterias coronarias. Corazón de tamaño normal. No hay derrame ni calcificaciones pericárdicas. Dilatación difusa del esófago asociada a contenido alimentario intraluminal. En los cortes que incluyen abdomen se advierte hidronefrosis severa bilateral.
IMPRESIÓN: Hay pequeño nódulo pulmonar calcificado con aspecto de un granuloma. Ateromatosis aorto-coronaria. Dilatación esofágica. Hidronefrosis severa bilateral.